Informe de TC de tórax

Hallazgos:
Examen técnicamente adecuado, con buena opacificación de la arteria pulmonar y sus ramas. No se observa defectos de llene sugerentes de trombos. Tronco de la arteria pulmonar mide 28 mm. Grandes vasos mediastínicos de calibre normal. Origen común de arteria carótida izquierda y braquiocefálica derecha como variante. Cámaras cardíacas de tamaño conservado, con relación VD/VI < a 1. No se observa derrame pericárdico. No se observa derrame pleural. Adenopatías paratraqueal inferior derecha y subcarinal de hasta 12 mm. Vía aérea central permeable. Extensas opacidades parcheadas en vidrio esmerilado de distribución periférica y peribroncovascular, algunas asociadas a engrosamiento septal con patrón en empedrado, que comprometen todos los lóbulos pulmonares, mayor a izquierda. Focos de condensación predominantemente periféricos en língula y lóbulos inferiores. No se observa lesiones óseas destructivas. Incidentalmente se observa disminución de la densidad hepática.

Impresión diagnóstica:
Sin evidencia de tromboembolismo pulmonar. Hallazgos pulmonares altamente sugerentes de neumonía por COVID-19. Adenopatías mediastínicas, de aspecto reactivo. Esteatosis hepática difusa.